TC de tórax
Hallazgos: Vía aérea principal permeable. Pulmones adecuadamente insuflados, sin imágenes de condensación ni nódulos sospechosos. Pequeño nódulo de 2 mm en lóbulo superior derecho sin cambios (imagen 106) No se identifica derrame pleural ni neumotórax. Corazón de tamaño normal. No se identifica derrame pericárdico. Grandes vasos mediastínicos de trayecto y calibre normales. Persiste ateromatosis parcialmente calcificada de la aorta torácica y sus ramas principales, con estenosis mayor al 50% de la arteria subclavia izquierda. También se identifica ateromatosis cálcica de arterias coronarias. Persiste aumento de tamaño del lóbulo tiroideo derecho de densidad heterogénea. No se observan linfonodos mediastínicos aumentados de tamaño. No se identifica lesiones óseas traumáticas ni destructivas. Cateter venoso central doble lumen con extremo distal en unión cavo atrial.
Impresión: Aumento de tamaño del lóbulo tiroideo derecho, que se sugiere estudiar de forma dirigida con ecografía. Ateromatosis aórtica y de troncos supraaórticos parcialmente calcificada, con estenosis significativa de la arteria subclavia izquierda.